Hallazgos: Examen técnicamente adecuado, con buena opacificación de la arteria pulmonar y sus ramas. No se observa defectos de llene en el árbol arterial pulmonar compatibles con trombos. Tronco de la arteria pulmonar de calibre normal, mide 24 mm de diámetro. Cámaras cardiacas de tamaño conservado, con relación VD/VI < 1. Aumento de grosor de las paredes del VI. Calcificaciones coronarias. Restantes vasos mediastínicos sin alteraciones. Ateromatosis calcificada aórtica y de ramas supraaórticas. No se observan linfonodos mediastínicos aumentados de tamaño. Superficies pleurales y pericardio sin alteraciones. No se observa derrame pleural ni pericárdico. Árbol traqueo-bronquial principal permeable. Engrosamiento de las paredes bronquiales en los lóbulos inferiores, mayor a derecha. No se observa imágenes de condensación o nódulos sospechosos. Atelectasias bibasales. Pequeñas opacidades en vidrio esmerilado centrolobulillares bibasales, mayores a derecha y en segmentos posterior del lóbulo superior derecho y lateral del lóbulo medio. Esqueleto torácico sin lesiones infiltrativas evidentes. Secuelas de fracturas costales a izquierda. Sonda enteral en estomago. Signos de daño hepático crónico. Colelitiasis. Nódulos renales hipodensos, de aspecto quístico bilaterales.
Impresión: Examen sin evidencias de tromboembolismo pulmonar. Opacidades en vidrio esmerilado centrolobulillares bilaterales, probablemente en contexto inflamatorio-infeccioso. Ateromatosis calcificada aortica y coronaria. Hipertrofia ventricular izquierda.